TC de tórax

Hallazgos:
Vía aérea principal permeable. Persisten imágenes alveolares retráctiles centrales en los lóbulos superiores, asociadas a nódulos y calcificaciones gruesas, mayores a derecha, de aspecto secuelar. Engrosamientos pleurales apicales calcificados. Atelectasias bibasales. No se observa focos de condensación. Nódulo de 4 mm en el segmento apical del lóbulo superior derecho (imagen 44). Otros nódulos periféricos de hasta 5 mm en lóbulo superior derecho y lóbulo medio. Leve engrosamiento septal bilateral y tenues opacidades en vidrio esmerilado peribroncovasculares. Derrame pleural laminar derecho y leve izquierdo. Grandes vasos mediastínicos permeables. Aumento de calibre del tronco arteria pulmonar hasta 31 mm. Leve aumento de tamaño del corazón a expensas de la aurícula izquierda. Leve cantidad de líquido pericárdico. Calcificaciones coronarias, aórticas y troncos supraaórticos. No se observa adenopatías mediastínicas ni hiliares. Pequeña hernia hiatal por deslizamiento. Catéter yugular derecho con extremo distal en vena cava superior. Esqueleto torácico sin lesiones destructivas.

Impresión:
Cambios de aspecto secuelar en lóbulos superiores. Algunos signos de edema intersticial. Leve derrame pleural izquierdo y laminar derecho. Pequeños nódulos pulmonares derechos de naturaleza indeterminada. Dilatación del tronco de la arteria pulmonar. Ateromatosis aortocoronaria y de troncos supraaórticos. Hernia hiatal.